Tomografía computada de tórax
Hallazgos: La pequeña opacidad nodular en relación a la cisura menor y el nódulo subpleural basal izquierdo no presentan cambios de morfología ni tamaño. No han aparecido otros nódulos. No se observan focos de condensación. Superficies pleurales normales. Grandes vasos de calibre y configuración normal. No se observan linfonodos hiliares o mediastínicos aumentados de tamaño. No se observan derrame pericárdico.
Impresión diagnóstica: Examen sin cambios al comparar con estudio anterior.